Tomografía computada de tórax

Descripción de hallazgos:
Se logró buena opacificación de la arteria pulmonar y sus ramas, sin identificar defectos de llene en el árbol arterial pulmonar compatibles con trombos. Tronco de la arteria pulmonar de calibre aumentado, mide 34 mm de diámetro. Cámaras cardiacas de tamaño conservado, con relación VD/VI < 1. Signos de hipertrofia del VI. Calcificaciones coronarias. Aorta de calibre normal, con placas parietales calcificadas. Adenopatías prevasculares, paratraqueales superiores e inferiores, subaorticas de hasta 16 mm. Linfonodos hiliares bilaterales de hasta 9 mm. Leve derrame pericárdico. Derrame pleural bilateral de moderada cuantía con atelectasia pasiva de lóbulos inferiores. Árbol traqueo-bronquial principal permeable, de paredes engrosadas. Enfisema centrolobulillar bilateral de predominio en lóbulos superiores. Imágenes de condensación peribroncovascular y periféricas en lóbulos inferiores. No se aprecian nódulos mayores de 4 mm. Esqueleto torácico sin lesiones traumáticas ni infiltrativas evidentes.

Impresión diagnóstica:
Examen sin evidencias de tromboembolismo pulmonar. Enfisema pulmonar. Focos de condensación bibasales. Derrame pleural bilateral de moderada cuantía, con atelectasia pasiva de lóbulos inferiores. Adenopatías mediastínicas, inespecíficas. Leve derrame pericárdico. Dilatación del tronco de la arteria pulmonar. Puede estar en contexto de hipertensión arterial pulmonar. Ateromatosis aorto-coronaria.